INFORME DE TC DE TÓRAX
DESCRIPCIÓN DE HALLAZGOS: Artefactos de movimiento que limitan parcialmente la evaluación. Engrosamiento de paredes bronquiales. La tráquea cervical presenta leve disminución de su lumen y desviación a derecha, determinado por bocio con nódulos hipodensos, y que se extiende hacia el mediastino anterior. Pulmones adecuadamente insuflados, sin imágenes de condensación ni nódulos mayores de 5 mm. Superficies pleurales y pericardio sin alteraciones. Corazón de tamaño normal. Calcificación en la válvula aórtica. Tronco de la arteria pulmonar de aumentada de calibre, mide 34 mm de diámetro. Restantes vasos mediastínicos de calibre normales. Placas ateromatosas parcialmente calcificada de la aorta, arco aórtico y vasos supraaórticos. No se observan linfonodos mediastínicos aumentados de tamaño. Linfonodos cervicales aumentados en número de hasta 6 mm de diámetro., sin variación respecto a estudio previo. Espondilosis dorsal sin cambios. Esqueleto torácico sin lesiones de aspecto agresivo. Tendinopatía cálcica de ambos hombros. Adenoma suprarrenal derecho sin cambios.
IMPRESIÓN: Leve engrosamiento de paredes bronquiales, posiblemente inflamatorio. Aumento de calibre de la arteria pulmonar. Bocio nodular con leve estenosis de la tráquea. Ateromatosis aortocoronaria y vasos supraaórticos.